Tomografía computada de tórax

Hallazgos:
Árbol traqueo-bronquial principal permeable. Pulmones adecuadamente insuflados, sin imágenes de condensación ni nódulos de aspecto sospechoso. Pequeño nódulo pulmonal en el segmento basal posterior del lóbulo inferior izquierdo, menor de 3mm. Fenómenos hipoventilatorios en ambas bases pulmonares. Mínimo derrame pleural derecho laminar. No se observa derrame pericárdico. Corazón de tamaño normal. Grandes vasos mediastínicos de trayecto y calibre normales. No se observan linfonodos mediastínicos aumentados de tamaño. Cambios inflamatorios en tejido supraclavicular izquierdo asociado a algunas adenopatías de hasta 15mm, descritas en TC de cuello contemporáneo. Dudoso defecto de llene en yugular interna izquierdo, que no se visualiza en fase venosa de TC de cuello. Cambios degenerativos en columna dorsal. Incidentalmente se observa aumento de atenuación del tejido adiposo perirrenal izquierdo y líquido en fascia lateroconal ipsilateral, de aspecto inflamatorio.

Impresión:
Fenómenos hipoventilatorios en ambas bases pulmonares asociado a mínimo derrame pleural derecho laminar. Cambios inflamatorios en tejido supraclavicular izquierdo asociado a algunas adenopatías.